Hallazgos:
Árbol traqueo-bronquial principal permeable. No se observa imágenes de condensación Nódulo pulmonar subsólido de 5 mm en el segmento superior del lóbulo inferior izquierdo (imagen 155) . Superficies pleurales y pericardio sin alteraciones. Corazón de tamaño normal. Grandes vasos mediastínicos de trayecto y calibre normales. Ateromatosis calcificada aortocoronaria y de vasos supraaórticos. No se observan linfonodos mediastínicos aumentados de tamaño. Esqueleto torácico sin lesiones traumáticas ni infiltrativas. Hernia hiatal por deslizamiento. Varices de esófago distal vía gastroesofágica.

Impresión diagnóstica:
Nódulo pulmonar subsólido del lóbulo inferior izquierdo, inespecífico. Ateromatosis aortocoronaria y de vasos supraaórticos. Hernia hiatal por deslizamiento. Varices esofágicas